Descripción de hallazgos: Tráquea y bronquios principales permeables, con engrosamiento de las paredes bronquiales y disminución de calibre del bronquio intermedio, sin cambios respecto a estudio previo. Persisten las bronquiectasias cilíndricas de lóbulos superiores, mayores a derecha. Engrosamientos pleuroparenquimatosos parcheados, bilaterales, de predominio en los segmentos apicales de lóbulos superiores, hasta los tercios medios. Enfisema paraseptal en los lóbulos superiores, con bulas en la superficie mediastínica de hasta 26 mm a izquierda. Persiste el nódulo espiculado del segmento basal lateral del lóbulo inferior derecho (imagen 229), sin cambios, mide 12 mm. Nódulos sólidos de hasta 4 mm, sin cambios. No se observa focos de condensación, derrame pleural ni neumotórax. Grandes vasos mediastínicos de trayecto y calibre conservados. Calcificación parietal en la raíz aórtica. Corazón de tamaño normal. Linfonodos mediastínicos menores de 10 mm. Esqueleto torácico sin lesiones destructivas.
Impresión: Nódulos pulmonares bilaterales, con nódulo dominante en el lóbulo inferior izquierdo, sin cambios. Engrosamientos pleuropulmonares de los lóbulos superiores, sugerentes de fibroelastosis pleuropulmonar, estables. Enfisema pulmonar leve.